TC de tórax
Hallazgos: Los nódulos pulmonares visibles en examen previo no presentan cambios de morfología ni tamaño. No han aparecido otros nódulos. No se observan signos de enfermedad intersticial ni focos de condensación. Banda atelectásica basal izquierda. Grandes vasos de configuración y calibre conservado. Corazón de tamaño normal. Linfonodos mediastínicos de tamaño normal.
Impresión: Control nódulos pulmonares, sin cambios al comparar con estudio previo de febrero de 2010.